Tomografía computada de tórax

Hallazgos:
Árbol traqueo-bronquial principal permeable. Condensación atelectásica en segmentos basales posteriores de ambos pulmones. Nódulo de 3 mm en segmento lateral de lóbulo medio. Superficies pleurales y pericardio sin alteraciones. Grandes vasos mediastínicos sin alteraciones. Linfonodos mediastínicos de tamaño normal. Corazón de tamaño normal Fractura conminuta no desplazada en tercio medio de clavícula izquierda. Fractura no desplazada en el cuerpo del tercer arco costal izquierdo.

Impresión diagnóstica:
Fractura conminuta no desplazada en tercio medio de clavícula izquierda. Fractura no desplazada en el cuerpo del tercer arco costal izquierdo. Nódulo en segmento lateral de lóbulo medio de naturaleza indeterminada.